TOMOGRAFÍA COMPUTADA DE TÓRAX

DESCRIPCIÓN DE HALLAZGOS:
Árbol traqueo-bronquial principal permeable. Opacidad en vidrio esmerilado en el segmento anterior del lóbulo superior derecho. Derrame pleural bilateral, leve a derecha y leve-moderado a izquierda, asociado a atelectasias subsegmentarias pasivas de los segmentos basales de ambos campos pulmonares, mayores a izquierda. No se observan imágenes de condensación ni nódulos. No se observa derrame pericárdico. Corazón de tamaño normal. Grandes vasos mediastínicos de trayecto y calibre normales. No se observan linfonodos mediastínicos aumentados de tamaño. Cambios degenerativos de la columna dorsal.

IMPRESIÓN:
Derrame pleural bilateral leve a moderado, sin signos de condensación pulmonar.